Tomografía computada de tórax
Descripción de hallazgos: Vía aérea principal permeable. Escasas secreciones traqueales. Persiste sin cambios de la imagen nodular dependiente de la pared anterior del bronquio fuente derecho. Han disminuido en tamaño y número los pequeños focos de condensación nodulares peribroncovasculares del lóbulo inferior izquierdo, marginados por leve vidrio esmerilado. Persiste imagen nodular del segmento superior del mismo lóbulo de similar tamaño. No se observa derrame pleural. Persiste mínimo derrame pericárdico. El resto del estudio sin variaciones significativas que consignar.